TC de tórax

Hallazgos:
Árbol traqueo-bronquial principal permeable y de calibre normal. Nódulos sólidos de 5 mm en el segmento apical del LSD (69), de 5 mm en segmento anterior de LSD (122), de 7 mm (275) en segmento basal medial del LID y de 12 mm central en segmento basal lateral del LII (279). Otros nodulillos menores de 5 mm subpleurales bilaterales. Algunas bandas parenquimatosas bibasales. No se observa focos de condensación. Pericardio de aspecto normal, sin derrame. Engrosamiento bilateral parcheado del aspecto posterobasal de la pleura, de hasta 7 mm de espesor, con calcificaciones en la pleural diafragmática derecha. No se observa derrame pleural. Corazón de tamaño normal. Grandes vasos mediastínicos permeables y de calibre normal. Arteria carótida común izquierda emergiendo del tronco arterial braquiocefálico, como variante. Arco aórtico y aorta descendente con ateromatosis cálcica. Leve dilatación de arterias bronquiales. Grandes adenopatías mediastínicas en los grupos prevasculares bilaterales, paraaórticas, subaórticas, paratraqueales superiores bilaterales e inferiores derechas, retrocrurales y paraesofágicas derechas, cervicales inferiores y supraclaviculares izquierdas y en la cadena mamaria interna izquierda superior, la de mayor tamaño de 21 mm en el eje menor subaórtica, el conglomerado prevascular izquierdo comprime parcialmente la vena braquiocefálica izquierda. Pared torácica sin lesiones infiltrativas. Secuelas de fracturas costales anteriores bilaterales. Pequeña hernia hiatal por deslizamiento. Pequeño nódulo hipodenso tiroideo derecho.

Impresión:
Adenopatías mediastínicas bilaterales, supraclaviculares y en cadena mamaria interna a izquierda. Nódulos pulmonares bilaterales de naturaleza indeterminada. Placas pleurales bilaterales compatibles con enfermedad pleural relacionada a asbesto. Ateromatosis aórtica. Hernia hiatal. Pequeño nódulo tiroideo derecho.